TC DE TÓRAX
DESCRIPCIÓN DE HALLAZGOS: Ha aumentado levemente el compromiso pulmonar difuso al comparar con estudio anterior. No se observa derrame pleural. La aorta ascendente mide 38 mm y la descendente 24 mm. El tronco de la arteria pulmonar mide 30 mm. Corazón de tamaño normal. Pericardio sin alteración. Aumento de tamaño del timo, sin cambios al comparar con estudio anterior. Adenopatías mediastínicas sin variaciones significativas. Adenopatías axilares.
IMPRESIÓN: Compromiso pulmonar difuso con leve progresión al comparar con estudio anterior. Adenopatías mediastínicas y axilares sin cambios.